Hallazgos: Árbol traqueo-bronquial principal permeable, escasas secreciones traqueales. No se identifican imágenes de condensación. Se ha agregado un nódulo en el segmento superior del lóbulo inferior derecho de 5 mm (imagen 136) y una opacidad nodular subpleural basal izquierda de 6 mm (imagen 278), está última que persiste con adquisición en prono. Nódulo sólido de 12 mm en el segmento basal posterior del lóbulo inferior derecho (imagen 196), sin cambios. Opacidad nodular cisural izquierda de 3 mm (imagen 157), con aspecto de un linfonodo intrapulmonar. Quiste aéreo de aspecto enfisematoso en lóbulo superior derecho. Superficies pleurales y pericardio sin alteraciones. Corazón de tamaño normal. Grandes vasos mediastínicos de trayecto y calibre normales. Como variante anatómica la carótida común izquierda se origena del tronco arterioso braquiocefálico. No se observan linfonodos mediastínicos aumentados de tamaño. Esqueleto torácico sin lesiones destructivas. Discreta espondilosis dorsal.
Impresión diagnóstica: Control de nódulo pulmonar en lóbulo inferior derecho, sin cambios. Han aparecido dos pequeños nódulos pulmonares derechos, indeterminados .Considerar un origen inflamatorio infeccioso dentro de las posibilidades. Resto del estudio sin nuevos hallazgos que consignar.